INFORME DE TC DE TÓRAX
DESCRIPCIÓN DE HALLAZGOS: No han aparecido nuevos nódulos. Los nódulos pulmonares bilaterales, menores de 1 cm. de diámetro, no presentan cambios con respecto a control previo. La lesión más grande ubicada en el segmento anterior del lobulo superior izquierdo, que había sufrido involución quistica, nuevamente se observa sólida y mide aproximadamente 1,7 cm. en su eje mayor. En control previo media aproximadamente 2 cm. en el eje mayor. El árbol tráqueo bronquial principal se observa permeable. No observo linfonodos mediastínicos aumentados de tamaño. Corazón de tamaño normal. No observo derrame pericárdico.